Hallazgos: Árbol traqueo-bronquial principal permeable. Pulmones adecuadamente insuflados, sin imágenes de condensación ni nódulos. Múltiples nódulos pulmonares bilaterales sólidos sin cambios significativos. En particular, el nódulo en el segmento basal posterior del lóbulo inferior derecho mide 13 mm (imagen 222) y el nódulo en el segmento apicoposterior del lóbulo superior izquierdo mide 9 mm (imagen 63), sin variación significativa de tamaño respecto a estudio previo. No han aparecido nuevos nódulos. No se identifica imágenes de condensación ni neumotórax. Bandas atelectásicas subsegmentarias bibasales. Superficies pleurales y pericardio sin alteraciones. Corazón de tamaño normal. Grandes vasos mediastínicos de trayecto y calibre normales. Ateromatosis cálcica en el arco aórtico, aorta descendente, en la arteria carótida común y subclavia izquierda, y en arterias coronarias. No se observan linfonodos mediastínicos mayores de 10 mm. Hernia hiatal por deslizamiento, con ascenso del fondo gástrico al tórax y hernia diafragmática posterior derecha con contenido adiposo, sin cambios respecto a estudio previo. Esqueleto torácico sin lesiones traumáticas ni infiltrativas evidentes. Reservorio de quimioterapia en región pectoral derecha, con extremo distal en aurícula derecha, sin cambios. Nódulos hipodensos en ambos lóbulos tiroideos.
Impresión diagnóstica: Control nódulos pulmonares bilaterales sin cambios respecto a estudio previo. Nódulos tiroideos. Hernia hiatal.